TC de tórax

Hallazgos:
Examen técnicamente adecuado, con buena opacificación de la arteria pulmonar y sus ramas. Dilatación y defecto de llene central en rama para el segmento anterior de lóbulo superior izquierdo, compatible con trombo. El tronco de la arteria pulmonar mide 26 mm de diámetro. Cámaras cardíacas de tamaño conservado, con relación VD/VI menor a uno. No se observa derrame pericárdico. Vasos supra-aórticos mediastínicos de calibre y trayecto conservados. Ateromatosis cálcica aórtica y de arterias coronarias. Calcificación en válvula aórtica. No se observa linfonodos mediastínicos aumentados de tamaño. Superficies pleurales y pericardio sin alteraciones. No se observa derrame pleural. Árbol tráqueo-bronquial principal permeable. Engrosamiento difuso de las paredes bronquiales. Enfisema centrolobulillar y paraseptal leve a moderado. Opacidades en reticulares y en vidrio esmerilado periféricas, asociadas a bronquiolectasias por tracción en tercio medio e inferior de ambos pulmones. No se observa panalización como hallazgo predominante. Nódulo calcificado en el segmento posterior del lóbulo superior derecho de 21 mm, benigno. Esqueleto torácico sin alteraciones.

Impresión:
Tromboembolismo pulmonar del lóbulo superior izquierdo de aspecto agudo, sin signos de sobrecarga ventricular derecha. Enfisema asociado a fibrosis pulmonar. Ateromatosis cálcica aortocoronaria.